Informe de TC de tórax
Hallazgos: Examen técnicamente adecuado, con buena opacificación de la arteria pulmonar y sus ramas. No se observan defectos de llene en el árbol arterial pulmonar compatibles con trombos. Tronco de la arteria pulmonar de 26 mm de diámetro. Cámaras cardiacas de tamaño conservado, con relación VD/VI < 1. Grandes vasos mediastínicos sin alteraciones. Ateromas parietales calcificados del arco aortico. No se observan linfonodos mediastínicos aumentados de tamaño. Superficies pleurales y pericardio sin alteraciones. Árbol traqueo-bronquial principal permeable. Pulmones adecuadamente insuflados, sin imágenes de condensación. Nódulo sólido de 4 mm en el segmento lateral del lóbulo medio. Bandas atelectasicas subsegmentarias bibasales. Esqueleto torácico sin lesiones. Incidentalmente se aprecian imágenes hipodensas renales bilaterales, la mayor de ellas mide 77 mm y se ubica en el polo superior del riñón derecho y presenta una calcificación en su interior.
Impresión: Examen sin evidencias de tromboembolismo pulmonar. Nódulo solido pulmonar derecho, de naturaleza indeterminada. Imágenes hipodensas renales bilaterales, de aspecto quístico, según lo descrito. Se sugieren evaluar en forma dirigida.